Tomografía computada de tórax
Descripción de hallazgos: Tráquea y bronquios principales permeables. Enfisema centro lobulillar en ambos lóbulos superiores. Área de vidrio esmerilado de 13 mm en el segmento anterior del lóbulo superior derecho. Estructura tubular de 21 mm de longitud en el segmento apicoposterior izquierdo, asociado a algunas calcificaciones en su interior compatible con broncocele. Pequeños nódulos calcificados en segmento apico posterior izquierdo. Corazón de tamaño normal. Pericardio sin alteraciones. Superficies pleurales normales. Grandes vasos mediastínicos de calibre y trayecto normales. Aorta ascendente mide 35 mm y la descendente 25 mm. El tronco de la arteria pulmonar mide 23 mm. Linfonodos mediastínicos de tamaño normal. Nódulo tiroideo izquierdo de 8 mm, y derecho de 3 mm. Disminución del calibre de la arteria subclavia a nivel de su origen con una placa ateromatosa hipodensa, homogénea, no calcificada que disminuye el calibre aproximadamente en 50% a este nivel.
Impresión diagnóstica: Enfisema pulmonar. Área en vidrio esmerilado en lóbulo superior derecho. Se sugiere controlar. Broncocele izquierdo. Ateromatosis en el origen de la arteria subclavia derecha. Nódulo tiroideo bilateral.